TC de tórax
Descripción de hallazgos: Se logra adecuado contraste a nivel de arteria pulmonar y ramas segmentarias. Se observa resolución de trombos descritos en examen previo, persistiendo solo pequeño defecto de lleno, no obstructivo, a nivel de la bifurcación de arteria para segmento basal posterior y basal lateral de LID. Arteria pulmonar a nivel de la bifurcación de calibre normal. Cámaras cardiacas de tamaño normal, sin desviación de septo y con relación VD/VI menor a 1. Árbol tráqueo-bronquial principal permeable. Grandes vasos mediastínicos de trayecto y calibre normal. Pulmones bien insuflados, sin imágenes de condensación ni nódulos. No se observa derrame pleural. No se observa linfonodos mediastínicos aumentados de tamaño.
Impresión: Control TEP con prácticamente total resolución de los trombos descritos previamente, persistiendo pequeño defecto de llene no obstructivo a nivel segmentario. No se observan signos de sobrecarga derecha.